HALLAZGOS:
Se han instalado dos tubos de drenaje en hemitórax derecho, uno en la región apical y otro en la región media hacia posterior. El derrame pleural derecho es de menor cuantía, sin embargo tabicado hacia la región posteromedial y con algunas burbuja de gas en su espesor. Los tubos de drenaje están en relación parcial con el lóculo previamente descrito. En el lado izquierdo se ha resuelto el derrame pleural. Tubo de drenaje con extremo en tercio medio adyacente al hilio. En la región superior del hemitórax derecho se observan clips quirúrgicos y una condensación apical asociado a leve cantidad líquido a este nivel, de aspecto postquirúrgico. Atelectasias en la base derecha en relación al derrame. En el mediastino se ha resuelto la colección retroesofágica descrita previamente. Se ha instalado un catéter de drenaje que recorre el trayecto de la colección que se observaba previamente. No hay gas en el mediastino o aparición de otras colecciones. Corazón y grandes vasos sin cambios. Moderado enfisema de la pared torácica bilateral.